TC de tórax
Hallazgos: Árbol traqueo-bronquial principal permeable. No se observan imágenes de condensación ni nódulos. Superficies pleurales y pericardio sin alteraciones. Corazón de tamaño normal. Grandes vasos mediastínicos de trayecto y calibre normales. Esqueleto torácico sin lesiones traumáticas ni infiltrativas evidentes. En imágenes de abdomen superior, al interior de la vesícula se observan imágenes de densidad cálcica compatibles con colelitiasis.
Impresión diagnóstica: Examen sin evidencias de lesión traumática. Colelitiasis.